INFORME DE TC DE TÓRAX
DESCRIPCIÓN DE HALLAZGOS: Árbol tráqueo-bronquial principal permeable. No se observa linfonodos mediastínicos aumentados de tamaño. Los nódulos pulmonares que aparecieron en TAC previo ya no son visibles. Tenues opacidades subpleurales en ambos lóbulos inferiores, de aspecto hipoventilatorio. Grandes vasos mediastínicos sin alteraciones. Cámaras cardíacas de tamaño normal. No se observa derrame pleural.